TC de tórax
Hallazgos: Árbol tráqueo-bronquial principal permeable. Grandes vasos mediastínicos de trayecto y calibre normal. Pulmones bien insuflados, sin sombras de condensación ni nódulos. Se evidencia una pequeña opacidad irregular subpleural apical izquierda, de 7mm de diámetro, de aspecto cicatricial. No se evidencian imágenes sugerentes de bulas. Leve cantidad de neumotórax residual izquierdo. No se observa derrame pleural. No se observa linfonodos mediastínicos aumentados de tamaño. Corazón de tamaño normal.
Impresión diagnóstica: Leve neumotórax residual izquierdo.